Hallazgos: Árbol traqueo-bronquial principal permeable. Enfisema centrilobulillar y paraseptal de predominio en lóbulos superiores. Nódulos pulmonares calcificados, los mayores de 3 mm en el segmento posterior del LSD, segmento superior del LID y segmento ápico-posterior del LSI. Bandas atelectásicas subsegmentarias en lóbulo medio, língula y ambos lóbulos inferiores. Superficies pleurales y pericardio sin alteraciones. Corazón de tamaño normal. Dilatación de la aorta ascendente, la que alcanza un diámetro de 48 mm. Restantes grandes vasos mediastínicos de calibre conservado. Leve ateromatosis cálcica aórtica y de arterias coronarias. Linfonodo paracardiaco anterior de 7 mm. Pequeña hernia hiatal por deslizamiento. Esqueleto torácico sin alteraciones significativas.
Impresión: Enfisema centrilobulillar y paraseptal. Dilatación de la aorta ascendente con aspecto de aneurisma. Leve ateromatosis cálcica aórtica y de arterias coronarias. Bandas atelectásicas subsegmentarias en lóbulo medio, língula y ambos lóbulos inferiores. Pequeña hernia hiatal por deslizamiento.